Informe de TC de tórax
Descripción de hallazgos: Se logra adecuada representación tanto de la aorta torácica, como de la arteria pulmonar. Aorta torácica de calibre normal, con ateroma leve del arco y segmento descendente. Las arterias bronquiales presentan origen habitual de la aorta descendente proximal, son muy finas (aproximadamente 1 mm). No se observa vasos colaterales transpleurales. El tronco y ramas de la arteria pulmonar son de calibre normal, permeables sin evidencia de tromboembolismo. No se demostró derrames pleural ni pericárdico. Tráquea y grandes bronquios permeables, no observo bronquiectasias. Densidades lineales irregulares de aspecto residual en ambos lóbulos inferiores.
Impresión diagnóstica: Estudio sin evidencia de hipertrofia de arterias bronquiales ni colaterales arteriales transpleurales. Ateromatosis aortocoronaria. Enfisema pulmonar leve.